HALLAZGOS:
Vía aérea principal permeable. Extensas opacidades en vidrio esmerilado asociadas a engrosamiento intralobulillar con patrón “en empedrado”, de distribución periférica, que comprometen todos los lóbulos pulmonares y afectan entre 40-50% del volumen pulmonar total. Bandas parenquimatosas subpleurales en segmentos basales posteriores de ambos lóbulos inferiores. No se observa nódulos pulmonares sospechosos. No se identifica derrame pleural. La arteria carótida común izquierda se une al tronco braquiocefálico derecho, como variante anatómica. Aumento del diámetro de la aorta ascendente en este estudio no gatillado, mide 42 mm. Ateromatosis cálcica de vasos supraaórticos, aorta y arterias coronarias. Restantes grandes vasos mediastínicos de trayecto y de calibre normal. Corazón de tamaño normal, no se observa derrame pericárdico. Linfonodos mediastínicos de tamaño normal. No se observa lesiones óseas de aspecto agresivo. Cambios degenerativos de la columna cervical.

IMPRESIÓN:
Hallazgos altamente sugerentes de neumonía por COVID 19. Ateromatosis aortocoronaria y de vasos supraaórticos. Aumento del diámetro de la aorta ascendente.